HALLAZGOS:
Árbol traqueo-bronquial principal permeable. No se observa imágenes de condensación ni nódulos sospechosos. Superficies pleurales y pericardio sin alteraciones. Corazón de tamaño normal. Grandes vasos mediastínicos de trayecto y calibre normales. No se observan linfonodos mediastínicos ni axilares aumentados de tamaño. Fractura con signos de consolidación en evolución del arco posterior de la onceava costilla derecha. Lesión en relación al arco anterior de la séptima costilla derecha que si bien impresiona corresponder a un rasgo de fractura, es de superficie algo irregular y presenta reacción perióstica, no pudiendo descartar un proceso infiltrativo subyacente.

IMPRESIÓN DIAGNÓSTICA:
Fractura con signos de consolidación en evolución de la séptima costilla derecha. La lesión descrita en relación al onceavo arco costal posterior derecho también impresiona corresponder a una fractura, sin embargo no es posible descartar un proceso infiltrativo subyacente. Se sugiere correlacionar con antecedentes clínicos y eventualmente controlar.